Tomografía computada de tórax
Descripción de hallazgos: Árbol traqueo bronquial principal permeable. No se observan focos de condensación. Opacidad triangular con densidad grasa de 17mm en relación a banda atelectásica y retracción pleural del lóbulo inferior izquierdo (imagen 253), sin cambios respecto a estudios previos. Superficies pleurales y pericárdicas sin alteraciones. Corazón de tamaño normal. Grandes vasos mediastínicos de calibre y trayecto normales. Ateromatosis marginal de la aorta. No se observan linfonodos mediastínicos aumentados de tamaño. Esqueleto torácico sin lesiones óseas traumáticas ni infiltrativas evidentes. Reservorio de quimioterapia subcutáneo en región pectoral derecha con extremo distal en vena cava superior.
Impresión: Opacidad triangular basal izquierda descrita previamente sin variaciones Ateromatosis aórtica.